Informe de TC de tórax

Descripción de hallazgos:
Vía aérea principal permeable. No se observa focos de condensación. Leve engrosamiento septal liso pulmonar bilateral. Derrame pleural leve bilateral mayor a izquierda. No se observa nódulos sospechosos. Nódulo calcificado en el lóbulo inferior izquierdo, benigno. Aumento de tamaño de la glándula tiroides, con pequeños nódulos hipodensos. Grandes vasos mediastínicos permeables, leve aumento de calibre del tronco arteria pulmonar, mide 31 mm. Corazón de tamaño normal, no se observa derrame pericárdico. Calcificaciones coronarias. Catéter central izquierdo con extremo distal en vena cava superior. Hernia hiatal por deslizamiento. Algunos linfonodos retropectorales y axilares levemente aumentados de tamaño hasta 11 mm a izquierda. Signos de edema de la pared torácica inferior. Sin lesiones óseas de carácter agresivo.

Impresión:
Leve derrame pleural bilateral mayor a izquierda. Algunos signos de edema pulmonar. Bocio. Ateromatosis aortocoronaria. Leve dilatación de la arteria pulmonar. Hernia hiatal.